TOMOGRAFÍA COMPUTADA DE TÓRAX
HALLAZGOS: Árbol tráqueo bronquial principal permeable. Tubo endotraqueal en posición baja, con extremo distal a aproximadamente 9 mm. de la carina. Persisten sin variaciones significativas las condensaciones de ambos lóbulos inferiores con pequeñas áreas de respeto de los segmentos superiores así como también múltiples focos de opacidad en vidrio esmerilado del lóbulo medio y lóbulos superiores con tendencia a la condensación. Corazón de tamaño normal. Gruesas calcificaciones a nivel del anillo valvular aórtico. No se observa derrame pericárdico. Grandes vasos mediastínicos son de trayecto y calibre normales. Ateromatosis aorto coronaria. Falta de opacificacion de la vena yugular interna derecha, hallazgo que pudiera corresponder a una trombosis o retardo en el contraste. Linfonodos paratraqueales derechos de hasta 11 mm. sin cambios significativos respecto al examen previo. Derrame pleural laminar bilateral. Esqueleto torácico sin evidencias de lesiones destructivas. Alambre de cerclaje esternal continuo. Catéter venoso central yugular interno izquierdo y sonda enteral sin cambios de posición.
IMPRESIÓN: Hallazgos compatibles con neumonía multifocal sin cambios significativos respecto del examen previo. Tubo endotraqueal en situación baja. Derrame pleural bilateral laminar. Resto del examen sin hallazgos sin variaciones significativas.